TOMOGRAFÍA COMPUTADA DE TÓRAX

HALLAZGOS:
Arbol traqueo bronquial principal permeable. Algunas secreciones en el lumen de la tráquea. Tubo traqueal con extremo distal a 20 mm de la carina. Condensaciones y atelectasias bibasales. No se identifican nódulos pulmonares mayores de 4 mm. Derrame pleural bilateral de leve cuantía, mayor a derecha. Grandes vasos mediastínicos de trayecto y calibre normales. Vía venosa central izquierda con extremo distal a nivel de la vena cava superior. Corazón de tamaño conservado. Linfonodos mediastínicos menores de 10 mm. Sonda esofágica avanzada hasta abdomen. Leve aumento de densidad del tejido adiposo cervical y del mediastino superior, inespecífico.

IMPRESIÓN:
Condensación y atelectasia parcial de lóbulos inferiores. Derrame pleural bilateral de leve cuantía.